Hallazgos: Vía aérea permeable. Corazón de configuración normal. No se observa derrame pericárdico. No se aprecian adenopatías mediastínicas. Ascenso del hemidiafragma izquierdo. No se reconocen focos de condensación ni masas. Atelectasias subsegmentarias bilaterales. No se observa derrame pleural ni neumotórax.
Impresión diagnóstica: Ascenso del hemidiafragma izquierdo. Atelectasias subsegmentarias bilaterales.